Informe de TC de tórax
Descripción de hallazgos: Examen técnicamente adecuado, con buena opacificación de la arteria pulmonar y sus ramas. No se observan defectos de llene en el árbol arterial pulmonar compatibles con trombos. Tronco de la arteria pulmonar de 25 mm de diámetro. Cámaras cardiacas de tamaño conservado, con relación VD/VI < 1. Calcificaciones en vasos coronarios. Grandes vasos mediastínicos de calibre conservado. Placas ateromatosas hipodensas parcialmente calcificadas en aorta, siendo más significativas en el arco y aorta descendente, algunas de éstas últimas de superficie algo irregular. Troncos supraaórticos permeables y elongados, los cuales muestran placas ateromatosas hipodensas parcialmente calcificadas. Como variante anatómica la arteria carótida común izquierda nace el tronco arterioso braquiocefálico. No se observan linfonodos mediastínicos aumentados de tamaño. Pericardio sin alteraciones. Árbol traqueo-bronquial principal permeable. Leves bronquiectasias cilíndricas en lóbulos inferiores, mayores a derecha. Pulmones poco insuflados, sin focos de condensación. Opacidades en banda en ambos lóbulos inferiores en língula y lóbulo medio, de aspecto atelectásico. Pequeñas opacidades nodulares centrolobulillares en vidrio esmerilado en língula y ambas bases pulmonares, asociado a engrosamiento bronquial leve en lóbulos inferiores. Esqueleto torácico sin lesiones agresivas evidentes. Secuelas de fractura del manubrio esternal y aplastamiento del cuerpo vertebral de L1. Glándula tiroides de aspecto heterogénea y aumentada de tamaño a expensas del lóbulo derecho, el cual se observan de contornos lobulados y con nódulos de hasta 17 mm.
Impresión: Examen sin evidencias de tromboembolismo pulmonar. Pequeñas opacidades nodulares centrolobulillares en língula y ambas bases pulmonares, de aspecto inflamatorio infeccioso. Ateromatosis aortocoronaria y de vasos supraaórticos. Bronquiectasias en lóbulos inferiores. Bocio multinodular, que se sugiere evaluar con ecografía.